TOMOGRAFÍA COMPUTADA DE TÓRAX

ANTECEDENTES:
Disnea en estudio. Neumonia versus tromboembolismo pulmonar.

DESCRIPCIÓN DE HALLAZGOS:
En el territorio vascular pulmonar no se observan defectos de llene que sugieran tromboembolismo. El tronco de arteria pulmonar de calibre normal. Corazón de tamaño normal. Aorta torácica de trayecto y calibre conservado. Como variante se observa una vena cava izquierda persistente, con ausencia el tronco braquiocefálico. Tráquea y bronquios permeables, de calibre normal. Extensos focos de vidrio esmerilado en el lóbulo superior derecho con relleno alveolar en segmento posterior y en la periferia segmento anterior. También se observa opacidades en vidrio esmerilado en menor magnitud de los lóbulos inferiores y en lóbulo superior izquierdo. En este último se observa una imagen nodular peribronquial, con un halo de vidrio esmerilado adyacente. Bandas atelectásicas basales bilaterales. Leve derrame pleural derecho.

IMPRESIÓN DIAGNÓSTICA:
Foco de vidrio esmerilado relleno alveolar bilateral mayor derecha. Además de neumonia, en el diagnóstico diferencial se sugiere considerar vasculitis - hemorragia alveolar. Leve derrame pleural derecho.